TC de tórax

Hallazgos:
Arbol traqueo-bronquial permeable. Pulmones adecuadamente insuflados, sin imágenes de condensación ni nódulos mayores de 3 mm. Tres pequeñas bulas apicales, la mayor de ellas a derecha, mide 10 mm. Superficies pleurales y pericardio sin alteraciones. Corazón de tamaño normal. Grandes vasos mediastínicos de calibre y trayecto normales. No se observan linfonodos mediastínicos aumentados de tamaño. Pectus excavatum con Índice de Haller de 2,7. Tilt esternal de 11° con inclinación izquierda.

Impresión:
Pectus excavatum. Indice de Haller de 2,7.